INFORME DE TC DE TÓRAX
HALLAZGOS: Árbol traqueo bronquial principal permeable. Bandas atelectásicas en el aspecto posterior de los segmentos superior y basal posterior del lóbulo inferior derecho. En el segmento basal posterior del lóbulo inferior derecho, se observa zona de aumento de la densidad en vidrio esmerilado de aproximadamente 26 mm. Corazón de tamaño normal. Ateromatosis aórtica calcificada coronaria. Grandes vasos mediastínicos de calibre y trayecto conservado. Ateromatosis del arco aórtico. No se observa linfonodos mediastínicos mayores de 10 mm de diámetro menor. Fractura de aspecto reciente del 11º arco costal izquierdo. Dudoso resalte de la superficie del cartílago costal del noveno arco derecho. Cambios degenerativos en la articulación glenohumeral en forma bilateral de predominio a derecha. En la pared abdominal, en el cuadrante superior derecho, justo por debajo del reborde costal, se identifica un defecto músculo - aponeurótico, con anillo de 41 x 43 mm, el saco herniario mide 102 x 23 x 23 mm en sus principales ejes y contiene contenido adiposo. Este saco está contenido por el músculo oblicuo externo del abdomen. Leve disminución difusa de la densidad hepática. Divertículos de colon, sin signos de complicación. Aumento de densidad del tejido adiposo de la raíz del mesenterio, con algunos linfonodos en su un espesor no mayor de 10 mm.
IMPRESIÓN DIAGNÓSTICA: Área focal en vidrio esmerilado del lóbulo inferior derecho, indeterminada. Se sugiere controlar en 3 meses. Hernia de la pared abdominal en el cuadrante superior derecho, con contenido adiposo, sin signos de complicación. Ateromatosis aortocoronaria. Signos de paniculitis mesentérica. Esteatosis hepática difusa. Diverticulosis de colon.